TC DE TÓRAX
DESCRIPCIÓN DE HALLAZGOS: Árbol traqueo-bronquial principal permeable. Divertículo traqueal. No observo imágenes condensación ni nódulos. Superficies pleurales y pericardio sin alteraciones. Corazón de tamaño normal. Grandes vasos mediastínicos de trayecto y calibre normales. No se observan linfonodos mediastínicos aumentados de tamaño. Esqueleto torácico sin lesiones traumáticas ni infiltrativas evidentes. Fractura por aplastamiento del cuerpo vertebral de L2 en su plataforma superior, impresiona secundario a osteopenia.
IMPRESIÓN DIAGNÓSTICA: Examen sin evidencias de diseminación endotorácica. Fractura por aplastamiento de L2.